TC de tórax
Hallazgos: Segmento Medida (mm) Anillo valvular aórtico 24 Porción sinusal 38 Unión sino-tubular 28 Aorta ascendente 365 Aorta ascendente distal 33 Arco aórtico transverso 26 Istmo 27 Aorta descendente 26 Aorta supradiafragmática 26 Aorta torácica de calibre y trayecto conservados en todos sus segmentos, con escasas placas ateromatosas. Medidas de la aorta Tronco de la arteria pulmonar de 23 mm de diámetro. Corazón de tamaño normal. Linfonodos mediastínicos de tamaño normal. Superficies pleurales y pericardio sin alteraciones. Árbol traqueo-bronquial principal permeable. Pulmones adecuadamente insuflados, sin imágenes de condensación ni nódulos sólidos mayores a 3 mm Esqueleto torácico con cambios degenerativos Nódulo hipodenso en lóbulo tiroideo izquierdo de 18 mm
Impresión: Aorta torácica de calibre normal. Nódulo tiroideo izquierdo